TC de tórax

Descripción de hallazgos:
Árbol traqueobronquial principal permeable. Cánula traqueal con extremo distal a 45 mm de la carina. Escasa secreciones traqueales bajas. Leve hidroneumotórax derecho con discreto componente cisural y asociado a engrosamiento pleuro-parenquimatoso en relación a trayecto de tubo pleural retirado. Atelectasias subsegmentarias de ambos lóbulos inferiores y posterior del LSD. Nódulo solidos de 4 mm poligonales paracisural derecho (imagen 172) y subpleural apicoposterior izquierdo (imagen 114), con características de linfonodos intrapulmonares. Corazón de tamaño normal. Pericardio fino. Placas calcificadas coronarias. Grandes vasos mediastínicos de trayecto y calibre conservados. Placas calcificadas en arco aórtico. Catéter epicutáneo izquierdo con extremo distal en vena cava superior. No se observan linfonodos mediastínicos aumentados de tamaño. Linfonodos epipericárdicos prominentes de hasta 8 mm. Sonda enteral con extremo distal en cuerpo gástrico. Fractura de tercio medio de clavícula izquierda, con leve desplazamiento y angulación de vértice craneal con callo óseo prominente. Fracturas del 2do al 8vo arcos costales anteriores izquierdo, 3ro y 4to con leve cabalgamiento, todos con signos de consolidación. Hígado con disminución difusa de su densidad.

Impresión diagnóstica:
Leve hidroneumotórax derecho. Atelectasias subsegmentarias bilaterales. Ateromatosis aortocoronaria. Fractura de clavícula y de arcos costales anteriores izquierdos, con signos de consolidación en evolución. Esteatosis hepática.